TC de tórax

Descripción de hallazgos:
Traquea y bronquios principales permeables. Pulmones de volumen normal, sin áreas de consolidación, existe un mínimo compromiso intersticial caracterizado por muy tenue opacidad reticular basal posterior, sin otras alteraciones asociadas. Nódulo periférico en vidrio esmerilado, de 6 mm en el segmento posterior del lóbulo superior derecho. En el mediastino no hay adenopatías. Corazón y grandes vasos de calibre y trayecto normal. Las imágenes del abdomen superior muestran colelitiasis.

Impresión diagnóstica:
Mínimo compromiso intersticial pulmonar, sin atributos de especificidad. Nódulo pulmonar indeterminado. Colelitiasis.